TC de tórax
Descripción de hallazgos: Examen técnicamente adecuado, con buena opacificación de la arteria pulmonar y sus ramas. No se observan defectos de llene en el árbol arterial pulmonar compatibles con trombos. Tronco de la arteria pulmonar de 25 mm de diámetro. Cámaras cardiacas de tamaño conservado, con relación VD/VI < 1. Aorta de trayecto y calibre conservados en todos sus segmentos. No se observan linfonodos mediastínicos aumentados de tamaño. Superficies pleurales y pericardio sin alteraciones. Árbol traqueo-bronquial principal permeable. Pequeño divertículo traqueal de 4 mm. Pulmones adecuadamente insuflados, sin imágenes de condensación. Pequeño nódulo de 3 mm en segmento basal lateral del lóbulo inferior derecho (imagen 124). Esqueleto torácico sin lesiones traumáticas ni infiltrativas evidentes.
Impresión diagnóstica: Examen sin evidencias de angeitis en el tórax. Nódulo pulmonar derecho, inespecífico.